TC de tórax
Descripción de hallazgos: Árbol traqueo-bronquial principal permeable. Áreas parcheadas difusas de vidrio esmerilado y condensaciones de predominio subpleural y hacia las bases. Superficies pleurales y pericardio sin alteraciones. Corazón de tamaño normal. Ateromatosis coronaria Grandes vasos mediastínicos de trayecto y calibre normales. Ateromatosis aórtica. Adenopatía subcarinal de hasta 11 mm. Esqueleto torácico sin lesiones aspecto agresivo.
Impresión diagnóstica: Hallazgos altamente sugerentes de neumonía COVID 19. Adenopatía mediastínica, inespecífica. Ateromatosis aortocoronaria.